Antecedentes: Sepsis de foco urinario. Obs fibrosis pulmonar. Hallazgos Tráquea y bronquios permeables, de calibre normal. Escasas secreciones bronquiales. Signos de enfermedad pulmonar intersticial fibrosa caracterizado por opacidades lineales e interfases irregulares de predominio cortical y periférico, con numerosas bronquiectasias por tracción y extensa panalización, de predominio basal. Heterogeneidad en el desarrollo de las lesiones. No se observan focos de condensación ni nódulos. No hay signos de atrapamiento aéreo. Superficies pleurales normales, sin derrame. Grandes vasos del mediastino de trayecto y calibre conservado. Placas de calcio a la pared aórtica y en arterias coronarias. Corazón de tamaño normal. Leve cantidad de líquido pericárdico. Pequeña hernia hiatal por deslizamiento. Linfonodos mediastínicos levemente aumentados de tamaño. Ganglio calcificado en el hilio derecho. Nódulos de schmorl en cuerpos vertebrales dorsales inferiores. Bocio.
IMPRESIÓN: Enfermedad pulmonar intersticial con patrón radiológico compatible con neumonia intersticial usual (UIP).